Hallazgos: Árbol traqueo-bronquial principal permeable. Pulmones adecuadamente insuflados, sin imágenes de condensación. Bula en LSI sin cambios con examen previo. Nódulos pulmonares bilaterales pequeños la mayoría de ellos sin cambios. Un nódulo de 7 mm del LSD no presenta variaciones. No se visualiza un nódulo de 5 mm en LM. Superficies pleurales sin alteraciones. Corazón de tamaño normal. Mínimo derrame pericardico. Grandes vasos mediastínicos de trayecto y calibre normales. No se observan linfonodos mediastínicos aumentados de tamaño. Esqueleto torácico sin lesiones.
Impresión: Nódulos pulmonares pequeños sin cambios. Sólo uno de ellos a derecha ya no se observa en este estudio. Mínimo derrame pericardico.